TOMOGRAFÍA COMPUTADA DE TÓRAX

HALLAZGOS:
Vía aérea principal permeable. Condensación y atelectasia parcial del lóbulo inferior derecho, principalmente en sus segmentos basal lateral y basal posterior. Leve derrame pleural derecho. Grandes vasos mediastínicos de calibre y trayecto conservados. Corazón de tamaño normal. Pericardio sin alteraciones. Linfonodos supraclaviculares izquierdos y retrocrurales bilaterales de hasta 6 mm. Linfonodos axilares bilaterales de hasta 14 mm. Osificación alargada irregular de las partes blandas profundas del aspecto anterior del remanente del 9no arco costal derecho, de aproximadamente 8.5 cm de longitud. Cambios post quirúrgicos en la pared torácica lateral derecha, con solución de continuidad que compromete desde el plano cutáneo hasta el plano muscular, en una extensión de aproximadamente 12 cm. Líquido laminar perihepático.

IMPRESIÓN:
Osificación en partes blandas del aspecto anterior del remanente de la 9na costilla derecha, ¿cambios post actínicos?. Solución de continuidad de las partes blandas de la pared torácica lateral derecha de aspecto postquirúrgico. Leve derrame pleural derecho asociado a condensación y atelectasia parcial del lóbulo inferior.